Tomografía computada de tórax
Descripción de hallazgos: Tráquea y bronquios principales permeables. Extenso compromiso en vidrio esmerilado que compromete principalmente ambos lóbulos inferiores y lóbulo medio, con extensión periférica hacia lóbulos superiores, asociado a engrosamiento septal de ambos lóbulos inferiores en sus segmentos basales. Pequeñas bandas atelectásicas en ambas bases pulmonares. No se identifica derrame pleural. Corazón de tamaño normal. No se observa derrame pericárdico. Grandes vasos mediastínicos y aorta de calibre normal. No se identifica linfonodos mediastínicos mayores de 10 mm de diámetro.
Impresión: Extenso compromiso en vidrio esmerilado de lóbulo medio y ambos lóbulos inferiores, compatible con infección por germen oportunista.